INFORME DE TC DE TÓRAX
HALLAZGOS: Vía aérea principal permeable. Atelectasias segmentarias y subsegmentarias bibasales que determinan disminución de volumen de los lóbulos pulmonares inferiores. No se observa focos de condensación ni nódulos pulmonares mayores de 6 mm. Derrame pleural marginal bilateral. Corazón de tamaño normal. No se observa derrame pericárdico. El tronco de la arteria pulmonar mide 30 mm. El resto de los grandes vasos mediastínicos presenta calibre y trayecto nomal. No se identifica linfonodos mediastínicos aumentados de tamaño. Esqueleto torácico sin lesiones infiltrativas evidentes.
IMPRESIÓN: Atelectasias basales bilaterales. Derrame pleural laminar bilateral.